Informe de TC de tórax
Antecedentes clínicos: Neoplasia renal con compromiso de la vena cava inferior.
Descripción de hallazgos: Tráquea y bronquios permeables. No se observan focos de condensación o nódulos sospechosos de compromiso secundario. Superficies pleurales normales. Corazón de tamaño normal. No se observan trombos intracavitarios. El trombo tumoral no alcanza la aurícula derecha. Grandes vasos aspecto tomográfico normal. No se observan defectos de llene en el territorio vascular pulmonar que sugieran trombos. Placas de calcio en el territorio coronario izquierdo. Linfonodos hiliares y mediastínicos de tamaño normal. Hernia hiatal por deslizamiento. Dilatación del sistema de la vena ácigos, compensatorio. En la estructura ósea destaca una lesión lítica del contorno medial de la cuarta costilla derecha de 7 mm de diámetro.
Impresión: Pequeña lesión lítica de la cuarta costilla derecha. Hernia hiatal.